TC de tórax

Hallazgos:
La arteria pulmonar y sus ramas presentan adecuada opacificación tras la administración de medio de contraste. El tronco de la arteria pulmonar se observa de calibre normal (mide 22 mm de diámetro). No se identifica defectos de llenado endoluminales. Cámaras cardiacas de tamaño normal. La relación ventrículo derecho - izquierdo es menor 1. Aorta impresiona de calibre conservado. No se identifica linfonodos mediastínicos mayores de 10 mm de diámetro. En el parénquima pulmonar no se observa alteraciones, así como tampoco derrame pleural.

Impresión:
Examen negativo para tromboembolismo pulmonar.